Informe de TC de tórax
Descripción de hallazgos: Traquea y bronquios principales permeables. En el parénquima pulmonar se observan opacidades en vidrio esmerilado en ambas regiones basales y condensación en el lóbulo inferior izquierdo, que puede estar dado por el fenómenos de aspiración. No se observan nódulos pulmonares. Grandes vasos de configuración y calibre conservado. Ateromatosis aórtica y de arterias coronarias. Corazón de tamaño normal. En la pared del esófago se observa moderada cantidad de gas en todo su trayecto, lo que es más destacado en la región media e inferior. También se observa gas periesofágico de escasa cuantía. No se observan nódulos ni masas esofágicas. En el mediastino no se observa linfonodos aumentados de tamaño.
Impresión: Las alteraciones visibles en el parénquima pulmonar son compatibles con aspiración. No se puede descartar un proceso infeccioso agudo sobreagregado especialmente en el lóbulo inferior izquierdo. Leve neumomediastino y neumatosis de la pared esofágica. Ateromatosis aórtica y de arterias coronarias.